TC de tórax

Hallazgos:
Arbol traqueo bronquial principal permeable. Grandes vasos mediastínicos de trayecto y calibre conservado. Pulmones adecuadamente insuflados. Pequeños nódulos en segmento anterior del LSI de 4 mm y superior del lóbulo inferior izquierdo de 3 mm. Quiste pulmonar del aspecto enfisematoso del segmento superior del lóbulo inferior izquierdo de 8 mm. No se identifica foco de condensación ni derrame pleural. Corazón de tamaño normal. Leve engrosamiento pericárdico. No se identifican linfonodos mediastínicos aumentados de tamaño.

Impresión:
Pequeños nódulos pulmonares de naturaleza indeterminada.